Informe de TC de tórax
Descripción de hallazgos: Tráquea y bronquios principales permeables. Al igual que en el estudio previo se observa múltiples bronquiectasias, con impactación mucosa y ocupación de lúmenes bronquiales por material con aspecto de secreciones, en ambos lóbulos inferiores mayor a izquierda, se asocia a focos periféricos de condensación principalmente en el segmento basal posterior del lóbulo inferior izquierdo, que no ha variado significativamente respecto a control previo. Persiste también un compromiso difuso de patrón reticular fino intra lobulillar, sin áreas de panalización, y que no ha variado significativamente respecto a control previo. No se observa derrame pleural. En el mediastino no hay evidentes adenopatías. Ateromatosis calcificadas aórticas, como variante anatómica hay una arteria subclavia derecha aberrante de curso retro esofágico. Corazón de tamaño normal. En forma incidental se observa una imagen calcificada esférica en el hilio esplénico compatible con aneurisma calcificado.
Impresión diagnóstica: Bronquiectasias en ambos lóbulos inferiores, asociado a foco de condensación persistente desde estudio previo, lo que sugiere organización. Aneurisma de paredes calcificadas en la arteria esplénica.